TOMOGRAFÍA COMPUTADA DE TÓRAX

HALLAZGOS:
Corazón y grandes vasos del mediastino de calibre y trayecto normales. Pericardio fino, sin derrame. Ganglio epipericárdico derecho de 8 mm (imagen 119), inespecífico. Tráquea, bronquios principales permeables, pulmones de volumen y arquitectura normal, sin focos de condensación. Atelectasias subsegmentarias bibasales. En el arco anterior de la séptima costilla derecha una lesión expansiva de partes blandas, que compromete ampliamente ambas corticales óseas, mide aproximadamente 7 cm, de aspecto neoplásico. Corazón y vasos del mediastino de calibre y trayecto conservados, sin alteraciones.

IMPRESIÓN DIAGNÓSTICA:
Lesión de aspecto neoplásica de arco costal bajo derecho, concordante con implante secundario.